Hallazgos: Árbol traqueo-bronquial principal permeable, con mínimo engrosamiento de la pared bronquial central. No se identifican imágenes categóricas de condensación ni nódulos sospechosos. Se aprecia áreas de vidrio esmerilado de distribución parcheada, peribroncovascular y periférica con algunas zonas de retículo y discreta dilatación bronquiolar a derecha. Leve engrosamiento septal de predominio bibasal. No se identifica neumotórax. Corazón de tamaño aumentado, con crecimiento de ambas aurículas y del ventrículo izquierdo. Pericardio sin alteraciones. Extensa ateromatosis cálcica de las arterias coronarias y stent en arteria coronaria derecha y circunfleja. Arteria pulmonar de calibre aumentado, mide 36 mm. Arteria aorta ascendente mide 37 mm y descendente 24 mm. Placas ateromatosas calcificadas en arco aórtico, aorta descendente y ramas supraaórticas. Linfonodos mediastínicos levemente aumentados de tamaño, de hasta 11 mm. Esqueleto torácico sin lesiones traumáticas ni infiltrativas evidentes. Leve espondilosis dorsal.
Impresión diagnóstica: Patrón de vidrio esmerilado y retículo que puede corresponder a una EPD. En algunas zonas este patrón se confunde con edema intersticial (engrosamiento septal). Se sugiere controlar post- compensación de su patología cardiaca. Aumento del tamaño cardiaco. Ateromatosis coronaria. Stent en arteria coronaria derecha y circunfleja. Aumento de diámetro de la arteria pulmonar, sugerente de hipertensión pulmonar. Ateromatosis aórtica.